TC de tórax
Hallazgos: Árbol traqueobronquial principal permeable. Focos de condensación y nódulos cavitados que predominan en el lóbulo superior izquierdo y en el segmento superior del lóbulo inferior izquierdo (a modo de ejemplo imágenes 60, 86, 103, 124), con un foco cavitado de mayor tamaño de 40 mm en el segmento anterior del LSD asociado a múltiples nódulos satélites que alcanzan hasta 15 mm. También se aprecian múltiples nódulos pulmonares bilaterales con significativo mayor compromiso del campo pulmonar izquierdo y algo menor en el lóbulo superior derecho. Opacidades nodulares centrolobulillares bilaterales, con morfología de "árbol en brote" y más evidentes en prácticamente todo el campo pulmonar izquierdo y en el segmento anterior del lóbulo superior derecho. Numerosas calcificaciones parenquimatosas en el lóbulo superior izquierdo, de aspecto secuelar. No se observa derrame pleural y ni pericardico. Grandes vasos mediastínicos de trayecto y calibre habitual. Leve calcificación parietal en el arco aórtico y aorta descendente. Corazón de tamaño normal. Calcificaciones en vasos coronarios. Pequeña adenopatía hiliar izquierda de 11 mm. Calcificaciones en linfonodos hiliares y subaórtico aórtico izquierdos. Esqueleto torácico sin lesiones óseas agresivas. Cálculo calcificado de 31 mm en la vesícula.
Impresión: Múltiples nódulos pulmonares y algunos focos de condensación cavitados asociados a signos de bronquiolitis infecciosa bilateral, con mayor compromiso en zonas altas particularmente del campo pulmonar izquierdo, hallazgos que sugieren etiología infecciosa, considerar como posibilidad TBC con signos de actividad. Adenopatía hiliar izquierda de aspecto reactivo. Ateromatosis aórtica y coronaria. Colecistolitiasis